Hallazgos: Vía aérea central principal permeable. No se identifican focos de condensación ni nódulos pulmonares sospechosos. Derrame pleural bilateral de densidad líquida, sin signos de loculación y mayor a izquierda, con atelectasia parcial de ambos lóbulos inferiores. Trazas de enfisema pulmonar centroacinar. Cámaras cardíacas de tamaño conservado. Engrosamiento liso y difuso del pericardio, que realza con el uso de contraste. Se asocia leve a moderado derrame pericárdico con un espesor de hasta 10 mm y densidad de máxima de 20 UH. Pequeñas adenopatías mediastínicas prevasculares, paratraqueales e hiliares derechas y subcarinal, esta última de hasta 16 mm. Algunos linfonodos calcificados hiliares derechos y axilares izquierdos. Tronco de la arteria pulmonar de 25 mm. Aorta torácica de calibre normal en todos sus segmentos. Esqueleto torácico sin lesiones agresivas evidentes. Aumento difuso del tamaño de glándula tiroides.
Impresión: Signos de pericarditis asociado a leve - moderado derrame pericárdico. Adenopatías mediastínicas, posiblemente reactivas. Derrame pleural bilateral, con atelectasias subsegmentarias bibasales. Trazas de enfisema pulmonar. Bocio.